Tomografía computada de tórax
Descripción de hallazgos: Examen técnicamente adecuado, con buena opacificación de la arteria pulmonar y sus ramas. En ambas arterias pulmonares se observa contenido hipodenso que obstruye completamente el lumen de la arteria pulmonar derecha, no logrando contrastarse hacia distal ninguna de sus ramas. La arteria pulmonar izquierda presenta un trombo que se extiende hacia los segmentos proximales de las ramas segmentarias basales y parcialmente para la arteria lingular. Tronco de la arteria pulmonar de 31 mm de diámetro. Cayado aórtico con placas de ateroma hipodensas y algunas calcificadas. Cámaras cardiacas de tamaño conservado, con relación VD/VI > 1. Grandes vasos mediastínicos sin alteraciones. No se observan linfonodos mediastínicos aumentados de tamaño. No se observa derrame pleural ni mediastínico. Árbol traqueo-bronquial principal permeable. Pulmones poco insuflados, sin imágenes de condensación ni nódulos mayores a 6 mm. Imágenes en vidrio esmerilado en ambas bases, mayores a izquierda, que podrían corresponder a áreas de hipoinsuflación. Esqueleto torácico con cambios degenerativos. Hernia hiatal sin signos de complicación. Quiste en lóbulo hepático derecho.
Impresión: TEP agudo de ambas arterias pulmonares, con signos de sobrecarga ventricular derecha. Dilatación de arteria pulmonar. Ateromatosis aórtica. Hernia hiatal sin signos de complicación.